INFORME DE TC DE TÓRAX

DESCRIPCIÓN DE HALLAZGOS:
Vía aérea principal permeable. Escasas secreciones traqueales. Persisten dos nódulos de 3 mm en lóbulo superior derecho (imágenes 131 y 153) sin variaciones 03/02/1016. No han aparecido nuevos nódulos. Superficies pleurales y pericardio sin alteraciones Corazón de tamaño normal. Ateromatosis coronaria. Arteria pulmonar y aorta torácica de calibre normal. Reservorio de quimioterapia en el espesor del tejido subcutáneo prepectoral izquierdo con extremo distal del catéter en la unión cavo atrial. No se observan adenopatías mediastínicas. Contenido líquido en el esófago torácico, inespecífico. Leve ginecomastia bilateral, sin cambios. No se identifica lesiones óseas de aspecto agresivo.

IMPRESIÓN:
Pequeños nódulos pulmonares en el lóbulo superior derecho sin cambios desde 2016. Resto sin cambios significativos que consignar.